TC de tórax
Hallazgos: Examen con artefactos de movimientos. Enfisema centrolobulillar. Bandas parenquimatosas de aspecto cicatricial calcificados en ambos lobulos superiores. Engrosamiento del intersticio axial y periferico. Areas de atenuacion en vidrio esmerilado en las zones gravitatorio dependientes de ambos lobulos superiores e inferiores. Árbol tráqueo-bronquial principal permeable. Grandes vasos mediastínicos de trayecto normal. Dilatacion de aorta torácica, la ascendente mide 39 mm y la descendente 33 mm Con calcificaciones parietales. Arteria pulmonar de calibre dentro de rangos normales (hasta 31 mm). Calcificaciones de arterias coronarias. Leve derrame pleural a izquierda. No se observa linfonodos mediastínicos aumentados de tamaño. Camaras cardiacas discretamente aumentadas de tamaño.
Impresión: Hallazgos compatibles con edema pulmonar posiblemente secundario a falla cardíaca. Enfisema pulmonar. Lesiones de aspecto cicatricial en lobulos superiores